INFORME DE TC DE TÓRAX
DESCRIPCIÓN DE HALLAZGOS: Examen técnicamente adecuado, con buena opacificación de la arteria pulmonar y sus ramas. No se observan defectos de llene en el árbol arterial pulmonar compatibles con trombos. Tronco de la arteria pulmonar de 28 mm de diámetro. Cámaras cardiacas de tamaño conservado, con relación VD/VI < 1. Resto de grandes vasos mediastínicos de trayecto y calibre normales. Ateromatosis cálcica de aorta.No se identifica signos de hematoma mural aórtico agudo ni flap de disección. No se observan linfonodos mediastínicos aumentados de tamaño. Superficies pleurales y pericardio sin alteraciones. Árbol traqueo-bronquial principal permeable. Patrón de mosaico de perfusión, inespecífico. No se observan imágenes de condensación. Nódulos pulmonares sólidos, uno ubicado en el segmento anterior del LSD de 5 mm (Imagen 49), dos en el segmento superior del LID de 4 mm (imagenes 95 y 101). Leve aumento de tamaño de la glándula tiroides. Esqueleto torácico sin lesiones traumáticas ni infiltrativas evidentes.
IMPRESIÓN: Examen sin evidencias de tromboembolismo pulmonar ni de patología aórtica aguda. Nodulos pulmonares derechos de naturaleza indeterminada. Ateromatosis cálcica aórtica.